TC DE TÓRAX

DESCRIPCIÓN DE HALLAZGOS:
Árbol traqueo-bronquial principal permeable. En el parénquima pulmonar se observan tenue opacidad en vidrio esmerilado con patrón en mosaico y lobulillos aislados de atrapamiento aéreo en espiración en los lóbulos inferiores, sin disminución del calibre de los vasos o dilatación bronquial. No se observan nódulos mayores de 4mm. Corazón de tamaño normal. Grandes vasos mediastínicos de calibre normales con origen común del tronco braquiocefálico derecho y carótida común izquierda, variante de la normalidad. No se observan linfonodos mediastínicos aumentados de tamaño. Esqueleto torácico sin lesiones óseas destructivas. En el parénquima hepático se observan múltiples lesiones de aspecto quístico que no realzan con contraste, la mayor de ellas en los segmentos VI-VII, de 9 cm de diámetro transverso,

IMPRESIÓN DIAGNÓSTICA:
Enfermedad pulmonar difusa con patrón de atenuación en mosaico, sin elementos de fibrosis. Quistes hepáticos.